Hallazgos:
Arbol traqueobronquial principal permeable. Se observa un tubo traqueal con su extremo de aproximadamente 4 cm de la carina. Ha disminuido en gran medida el neumomediastino y enfisema subcutáneo visibles en examen previo. Han aumentado los focos de condensación y derrames pleurales bilaterales que ahora son de leve y moderada cuantía a derecha e izquierda respectivamente. Dos tubos pleurales en cavidad pleural derecha, uno subpulmonar con su extremo distal en contacto con el derrame pleural en el seno costofrenico posterior. El otro en tercio superior, sin relacion con derrame ni neumotorax . Signos de esofagectomía con ascenso gástrico retroesternal y anastomosis término-terminal, con suturas metálicas a nivel de la anastomosis y corchetes metálicos en el lecho esofágico. No se observan colecciones mediastínicas. Tenues opacidades lineales periféricas en lóbulo superior izquierdo, ya visibles en examen previo, sin cambios. Corazón de tamaño normal. Aorta de calibre normal, con placas ateromatosas calcificadas parietales. Arteria pulmonar de calibre normal en su tronco y ramas principales. No se observa derrame pericárdico. Leve enfisema subcutáneo a nivel de la cervicotomía. Calcificaciones de arteria coronaria izquierda. Sonda enteral con su extremo en yeyuno. Línea venosa yugular derecha con su extremo en vena cava superior.

Impresión:
Signos de esofagectomía con ascenso gástrico y esófago-gastroanastomosis cervical anterior, sin evidencia de colecciones mediastínicas. Leve aumento del foco de condensación basal derecho y el derrame pleural izquierdo, que es de moderada cuantía.